Antecedentes clínicos:
Enfermedad mixta del tejido conectivo.

Hallazgos:
Tráquea y bronquio principales permeables. Densidades reticulares intra lobulillares en la corteza de ambos lóbulos inferiores con escasos elementos de fibrosis (bronquiectasia por tracción). No desaparecen en decúbito prono. El compromiso pulmonar es menor a un 10%. En los cortes en espiración se hace evidente un patrón de atenuación en mosaico, con lobulillos de menor atenuación en todo los lóbulos, lo que traduce algún grado de atrapamiento aéreo (aparentemente leve dado que todos presentan coeficiente de atenuación mayores de -850 UH y diferencias mayores de 100 UH con respecto a cortes en inspiración). Dilatación de esófago distal. Tronco de la arteria pulmonar de calibre dentro rangos normales (30 mm), sin embargo la relación AP/AA es mayor a 1. Corazón de tamaño normal. Pericardio fino.

Impresión diagnóstica:
Enfermedad intersticial fibrosante de escasa profusión. Signos de atrapamiento aéreo. Relación AP/AA mayor a 1 lo que puede traducir hipertensión pulmonar.